Tomografía computada de tórax
Descripción de hallazgos: Árbol traqueo-bronquial principal permeable. Bronquiectasias cilíndricas en el lóbulo medio y lóbulos inferiores. No se identifica focos de condensación. Tenues opacidades en vidrio esmerilado peribroncovasculares en los segmentos anterior y posterior del LSD. Micronódulos centrolobulillares en el lóbulo inferior izquierdo. Nódulo pulmonar en vidrio esmerilado de 6 mm en el segmento posterior del LSD (imagen 144). Bandas atelectásicas bibasales. Mínimo enfisema paraseptal y centrolobulillar en el lóbulo superior izquierdo y língula. Superficies pleurales y pericardio sin alteraciones. Corazón de tamaño normal. Grandes vasos mediastínicos de trayecto y calibre normales. Mínima ateromatosis cálcica en arco aórtico y arteria carótida izquierda. No se observa linfonodos mediastínicos aumentados de tamaño. Esqueleto torácico sin lesiones traumáticas ni infiltrativas evidentes.
Impresión: Bronquiectasias bilaterales. Vidrio esmerilado en el lóbulo superior derecho y pequeños nódulos centrolobulillares en el lóbulo inferior izquierdo, de aspecto inflamatorio. Nódulo pulmonar subsólido en el lóbulo superior derecho, de origen indeterminado. Se sugiere controlar en 6 a 12 meses. Mínimo enfisema pulmonar. Ateromatosis aórtica.